Tomografía computada de tórax
Hallazgos: Hay artefacto de movimiento respiratorio, lo que limita la valoración del territorio arterial pulmonar. Árbol traqueo bronquial principal permeable. Atelectasia pasiva basal posterior derecha. No observo derrame pleural. Leve enfisema paraseptal en lóbulos superiores. Aorta torácica de calibre normal, con ateromatosis no calcificada del arco y la porción descendente. Como variante anatómica hay una arteria subclavia derecha aberrante de curso retroesofágico. Arteria pulmonar de calibre normal. Corazón de tamaño conservado. No observo alteraciones pericárdicas. Esófago torácico con un leve engrosamiento parietal, presenta una sonda enteral que se encuentra plegada a nivel gástrico de modo que tiene su extremo distal en el tercio medio del esófago. No observo derrame pleural izquierdo, hay un mínimo derrame laminar derecho. Tronco de la arteria pulmonar de calibre normal. En las condiciones del estudio no visualizado defectos de llene hasta el nivel segmentario. Relación de diámetro ventrículo derecho - ventrículo izquierdo menor a 1. No observo nódulos pulmonares. No observo adenopatías mediastínicas. Adenopatías paracardiacas a derecha, de hasta 8 mm de diáemtro menor.
Impresión: Sonda enteral plegada a nivel gástrico. Sin evidencias de tromboembolismo pulmonar. Atwromatosis de la aorta, arteria subclavia derecha aberrante.